TC DE TÓRAX

DESCRIPCIÓN DE HALLAZGOS:
Árbol traqueo bronquial principal permeable. Se observan algunas secreciones bronquiales que se modifican con la tos. Densidades reticulares asociado a bronquiectasia a nivel de lóbulo medio de aspecto residual. Múltiples quistes enfisematoso en ambos campos pulmonares, el mayor de 13 mm. No se observa nódulos pulmonares sospechosos. Grandes vasos mediastínicos de trayecto y calibre conservado. No se observan linfonodos aumentados de tamaño. Corazón de tamaño normal. Superficies pleurales y pericárdica sin alteraciones. Estructura ósea sin lesiones.

IMPRESIÓN DIAGNÓSTICA:
Opacidad reticular en lóbulo medio, asociado a bronquiectasia cilíndrica, probablemente en contexto residual. Enfisema pulmonar Moderado.